INFORME DE TC DE TÓRAX
ANTECEDENTES CLÍNICOS: Control neumonía covid. Se cuenta con Angio TAC de tórax del 10/07/2020 para comparar.
HALLAZGOS: Vía aérea central principal permeable. Tráquea y bronquios impresionan de calibre conservado. Significativa disminución en densidad y extensión de las opacidades pulmonares bilaterales. En particular ya no se identifican imágenes de condensación, persistiendo densidades lineales y bandas parenquimatosas asociadas a opacidades en vidrio esmerilado de similar distribución a las ya conocidas. En este control existe mejor insuflación de los lóbulos inferiores. Corazón de tamaño conservado. Tronco de la arteria pulmonar de 23 mm. Aorta torácica y troncos vasculares supraaórticos sin cambios. Disminución del tejido partes blandas, que probablemente corresponderían a adenopatías. En este control ya no identifico linfonodos mediastínicos mayores de 10mm. Linfonodo para aórtico parcialmente calcificado, sin cambios. Pericardio fino, sin derrame. No se aprecia derrame pleural significativo. Esqueleto torácico sin lesiones agresivas evidentes.
IMPRESIÓN DIAGNÓSTICA: Control de neumonía Covid, con disminución significativa de las opacidades pulmonares bilaterales. Actualmente predominan las densidades lineales y bandas parenquimatosas. Resolución de las adenopatías mediastínicas e hiliares bilaterales.